Tomografía computada de tórax

Descripción de hallazgos:
Vía aérea principal permeable. No se observa focos de condensación. Tenues densidades lineales periféricas bibasales, inespecíficas. Persiste nódulo de 6 mm subpleural del segmento superior del LII (imagen 65). No se observa otros nódulos. No se observa derrame pleural. Grandes vasos del mediastino permeables y de calibre conservado. Corazón de tamaño normal. Linfonodos mediastínicos de tamaño normal. Esqueleto torácico sin lesiones destructivas.

Impresión:
Examen sin cambios respecto a estudios previos.